Tomografía computada de tórax
Hallazgos: Árbol traqueo bronquial principal permeable. No se observa imágenes de condensación ni nódulos sospechosos. Atelectasias subsegmentarias en lóbulo inferior derecho. Superficies pleurales y pericardio sin alteraciones. Corazón de tamaño normal. Grandes vasos mediastínicos de trayecto y calibre normales. Placas cálcicas en arco aórtico. No se observa linfonodos mediastínicos aumentados de tamaño. Esofagostomia cervical izquierda. Ascenso del cuerpo y fondo gástrico a la cavidad torácica, en posición retroesternal, con plano de sutura superior por detrás del manubrio esternal. No se observan colecciones mediastínicas. Esqueleto torácico sin lesiones traumáticas ni infiltrativas. Puente óseo entre el cuarto y quinto arco costal posterior derecho.
Impresión: Cambios quirúrgicos de ascenso gástrico al tórax.